TC de tórax

Hallazgos:
Tráquea y bronquios principales permeables. Diminución de volumen campo pulmonar izquierdo, con ascenso del hemidiafragma y atelectasias subsegmentarias en lóbulo inferior izquierdo y língula. No se identifican imágenes de condensación. Incipiente retículo subpleural en el aspecto anterior del lóbulo superior izquierdo, de aspecto post actínico. Nódulo de hasta 5 mm en segmento anterior del lóbulo superior derecho (imagen 115), también se definen otros pequeños nódulos de 4 mm en segmento anterior de ambos lóbulos superiores, de 3 mm en segmento lateral del lóbulo medio y subpleural de 3mm en segmento superior del lóbulo inferior izquierdo. No se observa de derrame pleural. Pericardio sin alteraciones. Corazón de tamaño normal. Grandes vasos mediastínicos de calibre y trayecto conservados. Aorta de calibre normal, con placas de ateroma calcificadas en las paredes. No se observan adenopatías mediastínicas ni axilares. Aumento de atenuación en el mediastino anterior, con densidad partes blandas, que no determina efecto de masa ni tampoco configura lesiones nodulares, que pudiera corresponder a tejido tímico hiperplásico. Lesión lítica bien definida en el aspecto posterior izquierdo del cuerpo vertebral de T3. Clips metálicos de marcación en mama izquierda.

Impresión:
Pequeños nódulos pulmonares bilaterales, indeterminados. Lesión lítica en cuerpo vertebral dorsal, no caracterizable por este método. Puede ser mejor evaluada con RM de estimarse necesario. Incipientes cambios post actínicos pulmonares izquierdos. Ascenso de la cúpula diafragmática izquierda asociado a atelectasias basales ipsilaterales. Ateromatosis aórtica.